TC de tórax
Hallazgos: Se logra adecuado contraste a nivel de arteria pulmonar y ramas segmentarias. No se observan defectos de llene sugerentes de trombos. Arteria pulmonar a nivel de la bifurcación de calibre normal. Cámaras cardiacas de tamaño normal, sin desviación de septo y con relación VD/VI menor a 1. Árbol tráqueo-bronquial principal permeable. Grandes vasos mediastínicos de trayecto y calibre normal. Linfonodos mediastínicos paratraqueales bilaterales e hiliares aumentados de tamaño, de 11 a 12 mm de diámetro en el eje menor. Enfisema centrolobulillar y paraseptal principalmente en los lóbulos superiores. Nodulo solido poligonal de 8 mm en el segmento lateral del LM, adosado a la cisura menor. Nodulo solido de 6 mm de diámetro en el segmento superior del LID. No se observa derrame pleural.
Impresión: Examen negativo para tromboembolismo pulmonar. Adenopatías hiliares y mediastinicas bilaterales. Pequeños nodulos pulmoares solidos de naturaleza indeterminada, el del LM con aspecto de linfonodo intrapulmonar